INFORME DE TC DE TÓRAX

HALLAZGOS:
Tráquea y bronquios principales permeables. Pulmones sin condensaciones ni nódulos sospechosos. Pequeños nódulos de 3 mm en los segmentos apical y anterior del LSD (im 81, 147 y 155). Nódulo subpleural de 6 mm en el segmento superior del LID (194). Nódulo en vidrio esmerilado de 6 mm en el segmento basal lateral del LID (204), Nódulos poligonales yuxtacisurales bilaterales con aspecto de linfonodos. No se identifica derrame ni engrosamiento pleural. No se observa linfonodos mediastínicos, hiliares ni axilares aumentados de tamaño. Grandes vasos mediastínicos de trayecto y tamaño conservado. Corazón de tamaño normal. No hay presencia de derrame pericárdico. Esqueleto óseo visible sin lesiones expansivas.

IMPRESIÓN:
Pequeños nódulos pulmonares de naturaleza indeterminada.